Hallazgos: Examen limitado por artefacto de movimiento respiratorio y estudio en espiración. Vía aérea principal permeable. Tubo endotraqueal con extremo a 15 mm de la carina. Focos de condensación de parte de los lóbulos inferiores, a derecha con áreas de menor densidad. Opacidades pulmonares nodulares de relleno alveolar y en vidrio esmerilado bilaterales, de predominio periférico, mayores a derecha. Derrame pleural laminar bilateral. No se observa neumotórax. Grandes vasos mediastínicos de calibre conservado. Corazón de tamaño normal. Linfonodos mediastínicos de tamaño normal. Linfonodos hiliares derechos de hasta 10 mm. Hernia hiatal por deslizamiento con pequeña invaginación del fondo gástrico dentro del esófago distal, asociada a dilatación proximal, con contenido líquido y gas.
Impresión: Focos de condensación de los lóbulos inferiores y opaciades nodulares de relleno alveolar bilaterales. Derrame pleural laminar bilateral. Linfonodos hiliares derechos levemente aumentados de tamaño. Tubo traqueal en posición baja.